HALLAZGOS:
Vía aérea principal permeable. Persisten las densidades centrolobulillares en vidrio esmerilado en los lóbulos inferiores. Nódulo sólido de 6 mm en el LII (imagen 94). Nodulo solido de 5 mm en el LID (imagen 128). Ambos sin cambios. Han desaparecido las bandas atelectasicas en el LII. Nódulo pulmonar calcificado de 4 mm en el lóbulo inferior derecho sin cambios. No se observa derrame pleural. Superficies pleurales y pericárdicas sin alteraciones. Grandes vasos mediastínicos de trayecto y calibre normales. El tronco de la arteria pulmonar mide 27 mm y la aorta ascendente mide 29 mm. No se observan linfonodos mediastínicos mayores a 10 mm. Imágenes de consolidación de fracturas costales de 5to y 6to arco costales izquierdos. Numerosos linfonodos axilares, mayor a izquierda, de relativo menor tamaño que en examen previo.

IMPRESIÓN DIAGNÓSTICA:
Densidades en vidrio esmerilado persistentes en las bases pulmonares, compatibles con enfermedad intersticial, sin caracteres de especificidad. Pequeños nodulos de naturaleza indeterminada en las localizaciones indicadas. Disminución de tamaño de las adenopatías axilares.. Fracturas costales conocidas.